Hallazgos: Tráquea y bronquios principales permeables, de calibre normal. Múltiples focos en vidrio esmerilado con áreas de relleno alveolar periféricos y algunos de morfología redondeada panlobares, de predominio en lóbulos inferiores, que afectan menos del 20% del volumen pulmonar total. No se observa derrame pleural. Adenopatía subcarinal y paratraqueal inferior derecha de hasta 10 mm. Corazón de tamaño normal. Sin derrame pericárdico. Ateromatosis aórtica y de vasos supraaórticos. Grandes vasos mediastínicos de trayecto y calibre normal. Esqueleto torácico sin lesiones infiltrativas ni traumáticas evidentes.
Impresión diagnóstica: Hallazgos descritos son sugerentes de neumonía por covid-19. Adenopatías mediastínicas. Ateromatosis aórtica y de vasos supraaórticos